Informe de TC de tórax

Descripción de hallazgos:
Vía aérea principal permeable. Leve engrosamiento difuso de las paredes bronquiales. Focos de relleno alveolar mal definidos que comprometen los segmentos basales posterior y lateral del lóbulo inferior izquierdo y en menor medida el segmento basal posterior del lóbulo inferior derecho, asociado algunas opacidades centrolobulillares que se extienden al segmento basal medial. No se identificaron nódulos de carácter sospechoso. Grandes vasos mediastínicos permeables y de calibre normal, placas de ateroma parcialmente calcificadas parietales aórticas. Corazón de tamaño normal, no se observa derrame pericárdico. Tampoco derrame pleural. Hernia hiatal por deslizamiento, con fondo gástrico y parte del cuerpo gástrico ascendidos al tórax. No se identificaron linfonodos mediastínicos aumentados de tamaño. Sin lesiones óseas infiltrativas.

Impresión:
Hallazgos compatibles con neumonía bibasal. Ateromatosis aórtica. Hernia hiatal.